Informe de TC de tórax
Descripción de hallazgos: Extensa condensación comprometiendo ambos lóbulos inferiores. Los bronquios lobares respectivos se observan permeables. Tubo endotraqueal cercano a la carina. Se observan artefactos de movimiento en ambos lóbulos superiores, lo que impide evaluar en forma adecuada el parénquima pulmonar a ese nivel.
Impresión: Línea venosas con su extremo distal en vena cava superior. Sonda enteral avanzada hasta abdomen. Pequeño derrame pleural laminar intracisural a izquierda.